Informe de TC de tórax

Descripción de hallazgos:
Vía aérea principal permeable. Al comparar con estudio previo, ha aparecido moderado derrame pleural derecho y ha aumentado el derrame pleural izquierdo, asociándose a atelectasia de los segmentos basales de los lóbulos inferiores. Atelectasia segmentaria del lóbulo medio, sin cambios y sin signos de obstrucción bronquial. Micronódulos en los lóbulos superiores, sin cambios. Grandes vasos mediastínicos permeables y de calibre normal, con algunas placas de ateroma calcificadas en aorta y tronco supraaórticos. Corazón de tamaño normal. Calcificaciones en arterias coronarias. Leve derrame pericardico. No se observa linfonodos mediastínicos mayores de 10 mm. Pequeño nódulo hipodenso tiroideo ístmico de 3 mm. Reservorio de quimioterapia izquierdo con catéter con extremo en cayado de la vena ácigos. Acentuada cifosis dorsal. Fractura por aplastamiento de cuerpo vertebral T12.

Impresión:
Derrame pleural moderado a derecha, no visible en estudio previo y de leve mayor cuantía a izquierda asociados a atelectasia segmentaria de lóbulos inferiores. Atelectasia del lóbulo medio sin cambios. Micronódulos pulmonares bilaterales sin cambios. Ateromatosis cálcica aórtica, de troncos supraaórticos y arterias coronarias. Leve derrame pericárdico. Fractura por aplastamiento del cuerpo vertebral T12.